Informe de TC de tórax
Hallazgos: En el territorio vascular pulmonar no se observan defectos de llene que sugieran tromboembolismo. Tronco de la arteria pulmonar de calibre normal. Corazón de tamaño normal. Pericardio sin alteraciones. Aorta torácica de trayecto y calibre conservado, sin imágenes de disección hematoma o ulcera penetrante. Linfonodos hiliares y mediastínicos de tamaño normal. Tráquea y bronquios permeables de calibre conservado. Opacidades hipoventilatorias posteriores bilaterales. No se observan focos de condensación ni nódulos sospechosos. No se observan lesiones óseas.
Impresión: Examen sin hallazgos significativos.